Hallazgos: Derrame pleural derecho de leve a moderada cuantía En la superficie diafragmática derecha se observa imagen sugerente de engrosamiento pleural. El árbol tráqueo bronquial principal se observa permeable. Las estructuras vasculares mediastínicas no presentan alteraciones. No se observa linfonodos mediastínicos aumentados de tamaño. Cámaras cardíacas de tamaño normal. No se observa derrame pericárdico.